Tomografía computada de tórax
Hallazgos: Se obtiene contraste adecuado de la arteria pulmonar. No se observa imagen de trombo. Tronco de la arteria pulmonar de calibre normal. Relacion VD/VI menor a 1. Foco de condensación en el lobulo inferior izquierdo, con bronquios permeables. Dos opacidades focales de morfología nodular en la periferia del segmento apicoposterior del lobulo superior izquierdo, uno de ellos con pequeñas imágenes aereas en su interior. Escasas imágenes de enfisema paraseptal asociadas a elementos de fibrosis cortical en ambos pulmones. Adenopatías mediastinicas paratraqueales bilaterales, subcarinales e hiliares izquierdas, las mayores de aproximadamente 15 mm en el eje menor. Aorta de de trayecto y calibre normal, con placas ateromatosas en sus paredes. No se observa derrame pleural. La glándula SSRR izquierda se observa engrosada, lo que se sugiere estudiar dirigidamente.
Impresión: Examen negativo para tromboembolia pulmonar. Foco de condensación del lobulo inferior izquierdo, compatible con neumonia. Las opacidades focales nodulares del lobulo superior izquierdo pueden corresponder a lesión neoplásica. Adenopatias mediastinicas bilaterales.